TC de tórax

Hallazgos:
Árbol traqueo-bronquial principal permeable. Se observa múltiples focos de condensación bilaterales, parcheados, de mayor magnitud hacia superior, con cierto respeto periférico y asociados a opacidades en vidrio esmerilado de distribución similar, con algunas imágenes de árbol en brote y signos de cavitación en lóbulo superior izquierdo. Superficies pleurales y pericardio sin alteraciones. Corazón de tamaño normal. Grandes vasos mediastínicos de trayecto y calibre normales. Linfonodos hiliares y subcarinales levemente aumentados de tamaño en rango no patológico, posiblemente reactivos. Esqueleto torácico sin lesiones.

Impresión diagnóstica:
Múltiples focos de condensación y opacidades en vidrio esmerilado bilaterales, mayor en lóbulos superiores, con algunas cavitaciones a izquierda, sugerente de origen infeccioso. Considerar infección por oportuniastas y TBC.